Antecedentes: Imagen nodular en el lóbulo superior derecho.
Hallazgos: En el segmento posterior del lóbulo superior derecho se observa una masa de 8,2 cm de diámetro mayor, homogénea, sin calcificaciones, con otras lesiones nodulares adyacentes de menor tamaño y que se asocia a estenosis del bronquio para el lóbulo superior izquierdo, compatible con una lesión neoplásica. La masa contacta con la cisura menor y mayor y alcanza hasta la superficie pleural y mediastínicas, sin evidentes signos de invasión. Adyacente a la lesión también se observa engrosamiento de septos interlobulillares. Adenopatías mediastínicas la mayor de ellas subcarinal de 19 mm. Posibles adenopatías hiliares derechas En el resto del parénquima destaca un engrosamiento de septos interlobulillares en el lóbulo medio y lóbulo inferior derecho. Dos nódulos no mayores de 4 mm en el pulmón izquierdo. Superficies pleurales normales. Corazón y grandes vasos de tamaño normal. Leve derrame pericárdico. Estructura ósea sin lesiones destructivas o infiltrativas.
Impresión: Masa pulmonar superior derecha de aspecto neoplásico. Adenopatías mediastínicas. Leve derrame pericárdico. Engrosamiento de septos interlobulillares en el pulmón derecho que puede estar dado por bloqueo linfático o linfangitis carcinomatosa.